ANTECEDENTES CLÍNICOS:
Síndrome de secreción inadecuada de ADH.

HALLAZGOS:
Tráquea y bronquios permeables, de calibre conservado. Parénquima pulmonar sin focos de condensación. Formación nodular de morfología arriñonada en relación a la superficie diafragmática derecha, con densidad central en rango de tejido adiposo, que impresiona corresponder a una pequeña lobulación o herniación diafragmática. Superficies pleurales normales. Leve dilatación de aorta ascendente de diámetro de hasta 42 mm. Placas de calcio en el cayado. Corazón de tamaño normal. No se observan adenopatías mediastínicas o hiliares. No se observan adenopatías supraclaviculares y/o axilares. Estructura ósea sin lesiones. Ascitis moderada.

IMPRESIÓN:
Examen sin hallazgos sugerentes de enfermedad neoplásica en el tórax.